Hallazgos: Alteracion difusa de la vía aérea caracterizada por engrosamiento parietal, bronquiectasias e impactación mucosa bronquial. Se asocia a patrón de atenuación en mosaico. El compromiso es mayor en el LSI, con bronquiectasias de tipo quístico y varicoso. En el lumen de una de ellas se observa una imagen redondeada de partes blandas que puede corresponder a acumulo de secreciones o micetoma. Tráquea y bronquios principales permeables. Traqueocele posterolateral derecho. Opacidades pleuro-plumonares apicales bilaterales de aspecto cicatricial. Pequeños focos de condensación lobulillar en ambos lóbulos inferiores y nodulos centrolobulillares agrupados. Superficies pleurales y pericardio sin alteraciones. Grandes vasos mediastínicos de trayecto y calibre normal. El tronco de la arteria pulmonar de 25 mm de diámetro. Ateromatosis calcificada aortica-coronaria. Espondilosis dorsal, resto del esqueleto torácico sin lesiones.
Impresión: Enfermedad de la vía aérea caracterizada por bronquiectasias y signos de bronquiolitis constricitiva. Signos sugerentes de bronquiolitis infecciosa en lobulos inferiores. Imagen sospechosa de micetoma en bronquiectasia quistica del LSI. Ateromatosis calcificada aórtico-coronaria.